TOMOGRAFÍA COMPUTADA DE TÓRAX
ANTECEDENTES: Asma de difícil control. Obs aspergilosis.
HALLAZGOS: Tráquea y bronquios permeables. Engrosamiento bronquial bilateral de predominio central con aspecto levemente arrosariado de las paredes bronquiales. No se observan bronquiectasias ni imágenes de impactación mucosa de la vía aérea. Foco de aumento de atenuación en vidrio esmerilado en la periferia de segmento ápico posterior izquierdo. No se observan focos de condensación ni nódulos sospechosos. Bandas atelectásicas subsegmentarias basales posteriores bilaterales. Superficies pleurales normales, sin engrosamientos o derrame. Aorta torácica y arteria pulmonar de calibre conservado. Corazón de tamaño normal. No se observan adenopatías hiliares o mediastínicas. Linfonodos cervicales inferiores y axilares normales. Estructura ósea sin lesiones destructivas o infiltrativas.
IMPRESIÓN: Cambios inflamatorios bronquiales. Foco de aumento atenuación en vidrio esmerilado del lóbulo superior izquierdo inespecífico, con mayor probabilidad de origen inflamatorio.